TC de tórax

Antecedentes:
Neoplasia pulmonar con metástasis pulmonar, ganglionar, ósea y hepática. Examen solicitado para evaluación de circulación medular (arteria de Adamkiewicz).

Hallazgos:
Aorta torácica de trayecto y calibre conservado. Placas de ateroma en la pared aórtica. Troncos supraaórticos permeables y de calibre normales. Nacimiento de las arterias arterias bronquiales e intercostales normales. Con este estudio no se observa con certeza el nacimiento o el trayecto de la arteria radicular magna, posiblemente dado su pequeño calibre y que no es posible definir las arterias medulares. Podría corresponder a una pequeña arteria que se observa al lado izquierdo a la altura de T8 y adyacente a la lesión osterolítica. Masa pulmonar izquierda sin cambios. No se han agregado focos de condensación. Nódulos pulmonares, adenopatías mediastínicas e hiliares sin variaciones. No se observan signos tromboembolismo pulmonar de este control. Lesión osteolítica en cuerpo vertebral sin cambios.